Descripción de hallazgos: Árbol traqueo-bronquial principal permeable. Pulmones hipoinsuflados, sin imágenes de condensación. No se observa derrame pleural ni neumotórax. Corazón de tamaño normal. Grandes vasos mediastínicos de trayecto y calibre normales. No se observan linfonodos mediastínicos aumentados de tamaño. Esqueleto torácico sin lesiones.
Impresión: Examen sin hallazgos patológicos.